Hallazgos: Tráquea y bronquios permeables y de calibre normal. Condensación de segmentos posteriores principalmente subpleural de ambos lóbulos inferiores, con opacidades nodulares peri bronquiales y centro lobulillares sugerentes de focos infecciosos. No se observa derrame pleural. No se visualiza nódulos pulmonares, sugerentes de implantes secundarios. Grandes de configuración y calibre conservado. Corazón de tamaño normal. Adenopatía adyacente a la aorta descendente de 26 mm. Adenopatía de la región retrocrural de 21 mm. También se visualizan otros linfonodos aumentados de tamaño en la región paraaórtica, no mayores de 10 mm.
Impresión: Focos de condensación pulmonar basal bilateral, compatibles con neumonía. Adenopatías mediastínicas posteriores y retrocrural.